TOMOGRAFÍA COMPUTADA DE TÓRAX

ANTECEDENTES CLÍNICOS:
Obs síndrome aórtico agudo.

HALLAZGOS:
Aorta de trayecto y calibre conservado. No se observan hallazgos sugerentes de disección, hematoma o úlcera penetrante. Troncos supraaórticos de calibre normal. Arterias coronarias visibles proximalmente, permeables. Arteria pulmonar de calibre conservado. En el territorio vascular pulmonar no se observan trombos. Corazón de tamaño normal. Linfonodos mediastínicos e hiliares de tamaño normal. Esófago de grosor conservado. Vía aérea permeable. No se observan focos de condensación o nódulos. Pleura normal. Estructura ósea sin lesiones destructivas o infiltrativas.

IMPRESIÓN:
Examen sin evidencia de enfermedad aórtica aguda.